TC DE TÓRAX

HALLAZGOS:
Se logra adecuada opacificación del tronco de la arteria pulmonar y sus ramas. Defecto de llene compatible con trombosis en las arterias para los segmentos anterior y ápico-posterior de LSI. El tronco de la arteria pulmonar mide 30 mm a nivel de la bifurcación, con una relación arteria pulmonar/ aorta menor a 1. Corazón aumentado de tamaño, con dilatación de ambas aurículas. Aorta de trayecto y calibre normal, con calcificaciones parietales en cayado y aorta descendente. Como variante anatómica se observa emergencia de la carótida común izquierda desde el tronco arterial braquiocefálico derecho. Bronquiectasias en segmento posterior de lóbulo superior derecho, de aspecto cicatrizal. Se asocian a algunas opacidades centrolobulillares, compatibles con impactación de vía aérea pequeña o brionquiolitis infecciosa. Engrosamiento del intersticio peribroncovascular, e impactación mucosa de algunos bronquios en lóbulo inferior derecho. Pequeño foco de condensación basal izquierdo en relación a derrame pleural laminar y hernia paraesofágica. No se observa linfonodos mediastínicos aumentados de tamaño. Hernia paraesofágica izquierda, con rotación órgano-axial de estomago.

IMPRESIÓN:
Tromboembolismo pulmonar de ramas segmentarias de LSI. Signos de impactación vía aérea pequeña y ocupación de lumen bronquial, asociado a engrosamiento intersticio peribronco vascular a derecha, y pequeño foco de condensación basal izquierdo, que podría estar en contexto de patología infecciosa. Cardiomegalia.